INFORME DE TC DE TÓRAX

HALLAZGOS:
Se obtiene contraste adecuado de la arteria pulmonar y sus ramas. El tronco de la arteria pulmonar se observa de calibre normal. No se observa defecto de llene sugerente de trombo. No se observa dilatación de las arterias bronquiales. Volúmenes pulmones conservados. Finas bandas atelectásicas en lóbulo medio, língula y segmento basal anterior del lóbulo inferior derecho. No se observa signos de enfermedad pulmonar difusa. El árbol tráqueo-bronquial principal se observa permeable. No se observa linfonodos mediastínicos aumentados de tamaño. Deformidad en cuña del cuerpo vertebral de D8 y D12 por aplastamiento de sus muros anteriores y plataformas superiores.